TC de tórax

Descripción de hallazgos:
Dilatación con nivel hidroaéreo y con retención de contenido a nivel del esófago cervical y extremo proximal en el tórax, con un cambio de calibre y leve engrosamiento parietal a nivel de la anastomosis esófago-gástrica, hacia distal el estómago ascendido presenta paredes de grosor conservado. Adenopatías mediastínicas: Aorto-pulmonar: 17 mm, subcarinal, 23 mm, paratraqueal inferior izquierda 11 mm. Estas adenopatías no eran visibles en el estudio previo. La aorta y la arteria pulmonar de calibre normal. Corazón de tamaño conservado. Remanente tímico aumentado de tamaño, de mayor tamaño que el estudio previo, sin nódulos ni masas intratímicas. Glándula tiroides de aspecto nodular y con calcificación en el lóbulo derecho. Reservorio de quimioterapia en pared torácica superior izquierda, con extremo distal en vena cava superior. Vía aérea central permeable. Pulmones de volumen normal, sin nódulos, masas ni alteración intersticial. Existe una banda parenquimatosa de aspecto atelectásico en el lóbulo inferior izquierdo. No se encontró lesiones óseas sospechosas.

Impresión:
Adenopatías mediastínicas no evidentes en estudio previo. Zona de cambio de calibre y retención de contenido hacia proximal en la anastomosis esófago-gástrica, compatible con estenosis a este nivel. Bocio nodular. Hiperplasia tímica. /addendum 19-Oct-12 Addendum creado por [NOMBRE] Addendum: Se aporta una TC con fecha 07 marzo 2012, con respecto a la cual: La adenopatía de la región aortopulmonar ha aumentado de tamaño desde 6 a 17 mm. La adenopatía subcarinal de 14 mm a 23 mm. La adenopatía paratraqueal inferior izquierda no era visible y ahora mide 11 mm. IMPRESION RADIOLOGICA: Aumento de tamaño de adenopatías mediastínicas.